Tomografía computada de tórax
Descripción de hallazgos: Árbol traqueo-bronquial principal permeable. Pulmones adecuadamente insuflados, sin imágenes de condensación. Pequeños nódulos subpleurales en ambos lóbulos superiores. Nódulo pulmonar menor a 2 mm en el segmento anterior del lóbulo superior derecho (imagen 124) Pequeños nódulos pulmonares calcificados bilaterales, benignos. Leve enfisema pulmonar en lóbulos superiores. No se identifica derrame pleural. Corazón de tamaño normal. Pericardio sin alteraciones. Ateromatosis de arterias coronarias. Grandes vasos mediastínicos de trayecto y calibre normales. Ateromatosis aórtica. Adenopatías hiliares bilaterales de hasta 12 mm. Linfonodos mediastínicos aumentados de en número, menores a 10 mm, algunos de ellos parcialmente calcificados. Esófago torácico de grosor y calibre conservado, sin evidentes lesiones. Esqueleto torácico sin lesiones traumáticas ni infiltrativas evidentes. Calcificación del ligamento longitudinal anterior. Cambios degenerativos de la columna dorsal.
Impresión: Leve enfisema pulmonar. Algunas adenopatías hiliares bilaterales asociado a pequeños nódulos pulmonares calcificados y nódulos subpleurales, compatible con inhalación de sílice. Ateromatosis aorto-coronaria.